Tomografía computada de tórax
Hallazgos: Árbol traqueo-bronquial principal permeable. No se identifican focos de condensación ni nódulos pulmonares. Superficies pleurales y pericardio sin alteraciones. Corazón de tamaño normal. Grandes vasos mediastínicos de trayecto y calibre normal. Tejido de partes blandas en mediastino anterior de morfología triangular compatible con el timo. No se identifican linfonodos mayores de 10 mm. No se identifican lesiones óseas de aspecto sospechoso.
Impresión: Estudio sin hallazgos patológicos.